Informe de TC de tórax

Hallazgos:
Examen técnicamente adecuado, con buena opacificación de la arteria pulmonar y sus ramas. Se observa defecto arterial segmentario basal lateral izquierdo compatible con tromboembolismo. Tronco de la arteria pulmonar de 31 mm de diámetro, sin cambios. Cámaras cardiacas de tamaño conservado, con relación VD/VI < 1. Grandes vasos mediastínicos sin alteraciones. No se observan linfonodos mediastínicos aumentados de tamaño. Ateromatosis aórtica. Progresión de las extensas opacidades en vidrio esmerilado bilaterales, de distribución peribroncovascular y periférica, asociadas a focos de condensación. Superficies pleurales y pericardio sin alteraciones. Árbol traqueo-bronquial principal permeable. Se ha desplazado en tubo traqueal, con extremo distal en bronquio principal izquierdo. Catéter venoso central yugular derecho, sin cambios posición. Se ha instalado sonda enteral con extremo distal en cavidad gástrica. Esqueleto torácico sin lesiones.

Impresión diagnóstica:
Tromboembolismo pulmonar agudo subsegmentario basal lateral izquierdo, sin signos de sobrecarga ventricular derecha. Desplazamiento del tubo traqueal con intubación monobronquial izquierda. Progresión del extenso compromiso parenquimatoso pulmonar bilateral, compatible con neumopatía COVID 19. Resto estudio sin cambios significativos.